Informe de TC de tórax

Hallazgos:
Árbol tráqueo-bronquial principal permeable. Grandes vasos mediastínicos de trayecto y calibre normal. Pulmones bien insuflados, sin imágenes de condensación. Nódulo calcificado de 3 mm. basal posterior izquierdo. No se observa derrame pleural. No se observa linfonodos mediastínicos aumentados de tamaño. Lesión costal en 9ª costilla derecha, esclerótica, con engrosamiento de partes blandas adyacente. Corazón de tamaño normal. En riñón derecho, en su tercio medio hay una lesión sólida de 22 mm de diámetro aproximado que realza de forma heterogénea con la administración de medio de contraste-.

Impresión diagnóstica:
Lesión costal derecha esclerótica, con engrosamiento de partes blandas adyacente, eventualmente caracterizar con cintigrafía.